Descripción de hallazgos:
Adquisición en espiración y con artefacto de movimiento respiratorio, mayor hacia las bases. Vía aérea principal permeable. Leve engrosamiento de la pared bronquial bilateral. No se observa focos de condensación. Algunas opacidades reticulares subpleurales bibasales, que no han variado. No se observa panal. No se observa derrame pleural ni pericárdico. Dilatación del tronco de la arteria pulmonar, mide 31 mm. Aorta permeable, de calibre conservado, con placas de ateroma calcificadas parietales, así como en los troncos supraaórticos. Corazón muy aumentado de tamaño, a expensas de las aurículas. Calcificaciones en arterias coronarias. No se observaron adenopatías. Nódulos hipodensos en el lóbulo tiroideo izquierdo. Signos de mastectomía izquierda. Fracturas del 2º al 7º arco costales anteriores derechos y del 5to al octavo arco costales anteriores izquierdos, no desplazadas. Acentuados cambios degenerativos glenohumerales izquierdos. Pequeña hernia hiatal por deslizamiento. Calcificación mamaria derecha.

Impresión:
Fracturas costales bilaterales, no desplazadas. Dilatación biauricular y dilatación de la arteria pulmonar. Ateromatosis aortocoronaria. Nódulos tiroideos.